TC DE TÓRAX
HALLAZGOS: Arbol traqueobronquial principal permeable. En el parénquima pulmonar se encontró enfisema severo de distribución preferente centrolobulillar y en lóbulos superiores. Múltiples nódulos pulmonares en ambos campos no calcificados: nódulo de 4,5 mm en el segmento anterior del lóbulo superior derecho. Nódulo de 3 mm en la región central del segmento lingular superior. Nódulo de 7 mm en segmento anterior del lóbulo superior derecho. Nódulo de 6,7 mm en segmento lateral del lóbulo medio. Nódulo de 4,6 mm en el segmento basal posterior del lóbulo inferior derecho. Nódulo de 3,6 mm en segmento lateral del lóbulo medio. Nódulo de 5,9 mm segmento basal posterior del lóbulo inferior derecho. Nódulo de 5 mm en segmento lateral del lóbulo medio. Bandas atelectásicas bibasales. Aorta y arteria pulmonar de calibre normal. No observo adenopatías mediastínicas. Corazón de tamaño normal. No hay derrame pleural ni pericárdico. Los cortes que incluyen abdomen muestran una estructura tubular bifurcada hipodensa del lóbulo hepático derecho asociada a calcificaciones lineales, plantea la posibilidad de una dilatación segmentaria de la vía biliar. Quistes de riñón izquierdo.
IMPRESIÓN: Múltiples nódulos pulmonares bilaterales, de aspecto tomográfico indeterminado Enfisema pulmonar severo. Posible dilatación segmentaria de la vía biliar, se sugiere estudio dirigido con colangio-RM.